Informe de TC de tórax

Antecedentes clínicos:
Cáncer gástrico.

Hallazgos:
Vía aérea superior permeable. Corazón de configuración normal. Mínimo derrame pericárdico. Ateromatosis aórtica y de arterias coronarias. No se evidencian adenopatías hiliares ni mediastínicas, tampoco maxilares ni supraclaviculares. Catéter venoso yugular derecho con extremo distal en vena cava superior. No se aprecian imágenes pulmonares nodulares sospechosas. Atelectasias subsegmentarias bibasales. Opacidad de decúbito bases pulmonares. No hay derrame pleural ni neumotórax. Compromiso degenerativo de la columna dorsal.

Impresión:
Mínimo derrame pericárdico. Calcificaciones coronarias y aórtica. Atelectasias subsegmentaria bilaterales.